Informe de TC de tórax

Hallazgos:
Adecuado contraste de la arteria pulmonar y sus ramas, no se observaron defectos de llenado que sugieran trombos. Tronco de la arteria pulmonar de calibre conservado, mide 27 mm. Corazón de tamaño normal, no se observa derrame pericárdico. Calcificaciones en arterias coronarias. Aorta torácica permeable y de calibre normal, con placas de ateroma calcificadas y no calcificadas parietales, destacando una placa no calcificada de superficie ulcerada en el arco. No se observa adenopatías. Derrame pleural laminar derecho. Vía aérea principal permeable. Trazas de enfisema pulmonar centrolobulillar. Algunas imágenes pulmonares bibasales en banda, que pudieran ser atelectásicas, mayor a derecha. No se observa focos de condensación. Sin lesiones óseas de carácter agresivo. Pequeña calcificación redondeada mamaria derecha. Glándula tiroides heterogénea, con algunos pequeños nódulos. Cálculos calcificados en el lumen vesicular. Nódulo suprarrenal derecho de 20 mm, sólido.

Impresión:
Sin evidencias de tromboembolismo pulmonar ni de neumonía. Derrame pleural laminar derecho. Ateromatosis aórtica y coronaria, con placa ulcerada en el arco aórtico. Bocio nodular. Enfisema pulmonar. Colelitiasis. Nódulo suprarrenal derecho.